TC de tórax

Descripción de hallazgos:
Examen técnicamente adecuado, con buena opacificación de la arteria pulmonar y sus ramas. Defecto de llene central hipodenso asociado a dilatación de la arteria segmentaria basal posterior derecha, compatible con TEP agudo. No se observan otros defectos de llene. Tronco de la arteria pulmonar de 29 mm de diámetro. Corazón levemente aumentado de tamaño, a expensas de cavidad izquierda, con relación VD/VI < 1. Grandes vasos mediastínicos de trayecto normal. Ateromatosis cálcica aórtica y coronaria. No se observan linfonodos mediastínicos aumentados de tamaño. Árbol traqueo-bronquial principal permeable. Moderado enfisema centrolobulillar, sin cambios. No se observan focos de condensación. Nódulos pulmonares derechos calcificados, sin cambios. Atelectasia basal izquierda. Moderado derrame pleural bilateral, mayor a izquierda, sin cambios significativos. Esqueleto torácico sin lesiones traumáticas ni infiltrativas evidentes. Tubo traqueal a 55 mm de la carina. Catéter yugular derecho y subclavio izquierdo con extremos distales en vena cava superior. Sonda enteral avanzada hacia abdomen. Laparostomía abdominal.

Impresión:
Tromboembolismo pulmonar agudo de la rama segmentaria basal posterior derecha sin signos de sobrecarga ventricular. Derrame pleural bilateral, mayor a izquierda, sin cambios. Atelectasia basal izquierda. Enfisema pulmonar moderado. Ateromatosis cálcica aorto - coronaria.